Descripción de hallazgos: Árbol traqueo bronquial principal permeable. En el parénquima pulmonar se confirma compromiso difuso caracterizado por áreas de enfisema centrolobulillar alternadas con imágenes aparentemente quísticas pero que parecen corresponder a compromiso panlobular de enfisema severo, comprometen prácticamente la totalidad de ambos campos pulmonares, con respeto relativo del segmento anterior del lóbulo superior derecho y los senos costofrénicos. No se observa áreas de condensación parenquimatosa. En el mediastino no se observa adenopatías. Calcificaciones de la aorta y extensas calcificaciones coronarias. Corazón aumentado de tamaño. Leve derrame pericárdico. Aumento significativo del diámetro de la arteria pulmonar que alcanza 3.5 cm, acompañado de aumento de diámetro de las ramas intrapulmonares. No observo derrame pleural. En cortes que incluyen abdomen se visualiza colelitiasis.
Impresión diagnóstica: Enfisema pulmonar severo. Signos de hipertensión pulmonar. Extensa ateromatosis coronaria. Leve derrame pericárdico. Colelitiasis.